Antecedentes clínicos: Obs neumonía.
Hallazgos: Tráquea y bronquios permeables. Foco de condensación en el segmento lateral del lóbulo medio, rodeado de vidrio esmerilado, con broncograma aéreo en su interior, sin hallazgos evidentes de necrosis. No se observan otros focos de condensación o nódulos sospechosos. No se observa derrame pleural. Aorta torácica y arteria pulmonar de calibre conservado. Corazón de tamaño normal. No se observan adenopatías hiliares o mediastínicas. Leve cantidad líquido pericárdico. Linfonodos cervicales inferiores y axilares normales. Estructura ósea sin lesiones destructivas o infiltrativas.
Impresión: Hallazgos compatibles con neumonía en el lóbulo medio.